Tomografía computada de tórax
Hallazgos: Árbol traqueo-bronquial principal permeable. Leves bronquiectasias cilíndricas difusas asociadas a fenómenos de impactación mucosa periférica en língula y lóbulo medio. No se observa imágenes de condensación ni nódulos sospechosos. Nódulo calcificado en el segmento basal anteromedial del lóbulo izquierdo, benigno. Pleura sin alteraciones. Corazón de tamaño normal. Pericardio sin alteraciones. Ateromatosis del arco aórtico y aorta descendente. Grandes vasos mediastínicos de trayecto y calibre normales. No se observa linfonodos mediastínicos aumentados de tamaño. Esqueleto torácico sin lesiones traumáticas ni infiltrativas evidentes.
Impresión: Bronquiectasias bilaterales. Ateromatosis aórtica.